Informe de TC de tórax
Hallazgos: Ha disminuido levemente el derrame pleural izquierdo. Grandes vasos mediastínicos permeables y de calibre normal. No se observa signos de sangrado activo en el tórax. Troncos supraaórticos permeables y de calibre normal. No se observa trombos en las ramas principales de la arteria pulmonar. Corazón de tamaño normal, sin derrame pericárdico. Sin adenopatías ni focos de condensación. Vía aérea principal permeable. Atelectasia parcial de los lóbulos inferiores. No se observa lesiones óseas de carácter agresivo. Nódulo pulmonar del lóbulo superior derecho sin cambios.